Informe de TC de tórax

Hallazgos:
Examen técnicamente adecuado, con buena opacificación de la arteria pulmonar y sus ramas. No se observan defectos de llene en el árbol arterial pulmonar compatibles con trombos. Tronco de la arteria pulmonar de 30 mm de diámetro. Cámaras cardiacas de tamaño conservado, con relación VD/VI < 1. Los restantes grandes vasos mediastínicos sin alteraciones. Ateromatosis calcificada en aorta y vasos coronarios. Adenopatía subcarinal, de 12 mm. Superficies pleurales y pericardio sin alteraciones. Árbol traqueo-bronquial principal permeable. Pulmones adecuadamente insuflados. Extensos focos de vidrio esmerilado que afectan todo en lóbulos pulmonares de predominio periférico y mayor compromiso de la lóbulos inferiores con discreto engrosamiento sexta del con apariencia de empedrado y pequeños focos de consolidación pulmonar en ambas bases pulmonares.. Atelectasias subsegmentarias en los segmentos posteriores de ambos lóbulos inferiores. No se observa derrame pleural ni neumotórax. Esqueleto torácico sin lesiones. Espondilosis. Incidentalmente se identifica disminución de la densidad del parénquima hepático, sugerente esteatosis.

Impresión:
Examen sin evidencias de tromboembolismo pulmonar. Hallazgos descritos son altamente sugerente neumonía por covid-19. Adenopatía subcarinal. Leve dilatación del tronco arteria pulmonar. Ateromatosis aortocoronaria. Esteatosis hepática.